Hallazgos:
Tráquea y bronquios de calibre normal, permeables. No se observan secreciones traqueales en la actualidad. Diminución del tamaño de nódulos pulmonares sólidos no calcificados bilaterales, a modo de ejemplo un nódulo del lóbulo inferior izquierdo mide 8 mm versus 12 mm. (Imagen 221). Nódulos pulmonares parcialmente calcificados en ambos lóbulos inferiores, sin variación. No se observa nuevo nódulos pulmonares. Resolución parcial del vidrio esmerilado difuso pulmonar bilateral, persistiendo leve compromiso perihiliar. No se han agregado áreas de condensación. Banda parenquimatosa fibro retráctil del lóbulo superior derecho. Moderado enfisema pulmonar centrolobulillar. No se ha agregado derrame pleural. Corazón de tamaño normal. Arteria pulmonar de calibre conservado. Aorta calibre y trayecto normales. Tronco vasculares supraaórticos permeables. No se han agregado adenopatías en mediastino. Linfonodo axilar izquierdo de gran tamaño, sin cambios. Pared torácica sin evidencias de lesiones. No se han agregado lesiones óseas destructivas.

Impresión:
Disminución de tamaño de nódulos pulmonares sólidos no calcificados bilaterales, lo que sugiere nódulos de naturaleza inflamatorio - Infecciosa. Resolución parcial del vidrio esmerilado difuso bilateral. Moderado enfisema pulmonar.